Tomografía computada de tórax
Hallazgos: Extensas calcificaciones del plano valvular aórtico. Aorta torácica de calibre y trayecto conservados en todos sus segmentos, con compromiso ateromatoso hipodenso difuso y circunferencial, con calcificaciones marginales, con extensión a troncos supraaórticos, especialmente a nivel del orígen del tronco braquiocefálico derecho, donde se observa una placa hipodensa que determina una reducción del lumen de aproximadamente un 60%. No se observa imágenes parietales hiperdensas ni flap de disección. Como variante anatómica, se observa que la arteria vertebral izquierda se origina en el arco aórtico. A nivel infradiafragmático se observa un tronco celíaco-mesentérico (orígen común del tronco celíaco y la arteria mesentérica superior), que presenta calcificaciones en su origen. Arterias renales permeables. Medidas de la aorta: Segmento Medida (mm) Anillo valvular aórtico 26 Porción sinusal 35 Unión sino-tubular 27 x 31 Aorta ascendente proximal 35 Aorta ascendente distal 32 Arco aórtico transverso 30 Arco aórtico distal 25 Istmo 22 Aorta descendente 26 Aorta infradiafragmática 24 Aorta a la altura del tronco celíaco -mesentérico 19 Aorta a la altura de las arterias renales 18 Aorta infrarrenal 16 Tronco de la arteria pulmonar de 30 mm de diámetro. Leve aumento de tamaño de la aurícula izquierda. Moderado aumento de grosor de las paredes del VI. Ateromatosis coronaria. Linfonodos mediastínicos de tamaño normal. Superficies pleurales y pericardio sin alteraciones. Árbol traqueo-bronquial principal permeable. Pulmones sin imágenes de condensación. En la periferia del segmento lateral del lóbulo medio se observa un nódulo de 7 mm, con una gruesa calcificación central, de aspecto no agresivo. Atelectasias subsegmentarias en lóbulos inferiores y lóbulo medio. Esqueleto torácico sin lesiones traumáticas ni destructivas.
Impresión: Extensa enfermedad ateromatosa aórtica difusa. Placa de ateroma hipodensa en el origen del tronco arterial braquiocefálico, que determina una estenosis de aproximadamente 60% del lumen. Signos de valvulopatía aórtica. Hipertrofia ventricular izquierda. Ateromatosis coronaria.